TC DE TÓRAX
DESCRIPCIÓN DE HALLAZGOS: Cateter de via venosa central en vena cava superior. Árbol tráqueo-bronquial principal permeable. Nacimiento del bronquio para segmento posterior del lóbulo superior derecho directamente desde bronquio intermedio. Grandes vasos mediastínicos de trayecto y calibre normal. Pulmones bien insuflados, sin sombras de condensación ni nódulos. No se observa derrame pleural. No se observa linfonodos mediastínicos aumentados de tamaño. Corazón de tamaño normal.
IMPRESIÓN DIAGNÓSTICA: Examen sin hallazgos patológicos.